Antecedentes:
Psicosis lúcida en estudio.

Hallazgos:
Vía aérea permeable. Secreciones bronquiales. Parénquima sin focos de condensación o nódulos mayores de 5 mm. Bula superior izquierda de 23 mm. Superficies pleurales normales. Aorta de trayecto y calibre conservado. Arteria pulmonar de calibre normal. Corazón de tamaño normal. Linfonodos hiliares y mediastínicos sin alteraciones. Cambios degenerativos de columna dorsal. Nódulo tiroideo izquierdo de 27 mm. Nódulo en mama izquierda de 11 mm bien delimitado.

Impresión diagnóstica:
Nódulo tiroideo izquierdo. Pequeño nódulo mamario izquierdo.